TC DE TÓRAX

HALLAZGOS:
Árbol traqueo-bronquial principal permeable. Parénquima pulmonar sin imágenes de condensación ni nódulos pulmonares mayores de 4 mm. Corazón de tamaño normal. No se observa derrame pericárdico. Grandes vasos mediastínicos de trayecto y calibre conservado. Ateromatosis de aorta y sus ramas principales, así como también de arterias coronarias. No se observan linfonodos mediastínicos aumentados de tamaño. Cambios post quirúrgicos en esófago distal con anastomosis entero-esofágica, sin colecciones ni masas adyacentes. Aumento de volumen de glándula tiroides, con algunas imágenes nodulares hipodensas y calcificaciones intraparenquimatosas, sin cambios respecto a examen previo. Esqueleto torácico sin lesiones óseas destructivas. Pequeño nódulo subcutáneo superficial torácico anterior de 10 mm, inespecífico, sin cambios.

IMPRESIÓN:
Examen sin evidencias de diseminación torácica de primario conocido. Ateromatosis aorto-coronaria. Bocio multinodular, sin cambios respecto a examen previo.